Tomografía computada de tórax
Hallazgos: El árbol traqueo bronquial principal se observa permeable. Opacidades reticulares y en vidrio esmerilado parchadas bilaterales, con mayor extensión en el pulmón derecho. En algunas zonas se asocia a focos de mayor densidad sugerentes de relleno alveolar. También se aprecia algunas imágenes aisladas de densidades centrolobulillares con configuración en árbol en brote. Finas bandas atelectásicas en el lóbulo inferior izquierdo y língula. Arteria pulmonar de calibre normal. Cambios en el esqueleto óseo visible compatibles con una osteodistrofia renal.
Impresión diagnóstica: Los hallazgos descritos son compatibles con hemorragia alveolar. Sin embargo, la presencia de densidades centrolobulillares en “arbol en brote” hacen necesario plantear la posibilidad de un cuadro infeccioso sobreagregado.